Informe de TC de tórax
Hallazgos: Adecuada opacificación del tronco de la arteria pulmonar y sus ramas. No se observan defectos de llenado sugerentes de trombos. El tronco de la arteria pulmonar alcanza 20 mm de diámetro. El calibre de las arterias bronquiales se encuentra dentro del rango normal. La relación entre el diámetro del ventrículo derecho y el ventrículo izquierdo es menor a 1. No se observan adenopatías mediastínicas, derrame pericárdico ni derrame pleural. No se observan focos de condensación pulmonar. Pequeñas placas ateromatosas calcificadas aórticas, sin estenosis luminal.
Impresión: Examen negativo para TEP.